Tomografía computada de tórax
Hallazgos: Tráquea y bronquios principales permeables. En el segmento posterior del lóbulo superior derecho se visualiza un foco de condensación con broncograma aéreo, con límite en la cisura. No se observan imágenes de cavitación. Pequeño foco de condensación en la língula y en el segmento antero medial y lateral del lóbulo inferior izquierdo, asociado a banda atelectásica en este mismo nivel. No se observa derrame pleural. Grandes vasos de configuración y calibre conservado. Corazón de tamaño normal. No se observan linfonodos hiliares o mediastinicos aumentados de tamaño. Glándulas suprarrenales normales. Esteatosis hepática.
Impresión: Hallazgos compatibles con neumonia que compromete principalmente el lóbulo superior derecho.